TC DE TÓRAX

HALLAZGOS:
Árbol tráqueo-bronquial principal permeable. Grandes vasos mediastínicos de trayecto normal. Tronco de arteria pulmonar de calibre aumentado, mide 50 mm. Calcificaciones parietales de arteria aorta y del anillo valvular mitral. Extensa calcificación de las coronarias. Pulmones sin imágenes de condensación. Se observa un nódulo subpleural de 7 mm, bien definido, en el segmento basal posterior del LII, y de otro de similares características basal posterior derecho. No se observa derrame pleural. Linfonodo axilar izquierdo de 11 mm de diámetro menor. Numerosos linfonodos mediastínicos de tamaño menor a 10 mm. Corazón de tamaño aumentado, a expensas principalmente de cavidades derechas, desviación a derecha del septo auricular. Bocio intratorácico. Lóbulo derecho mide 28 mm de diámetro AP.

IMPRESIÓN:
Signos de hipertensión pulmonar y sobrecarga de ventrículo derecho. Ateromatosis coronaria. Bocio tiroideo intratorácico. Nódulos pulmonares de naturaleza indeterminada.